Informe de TC de tórax

Descripción de hallazgos:
Árbol tráqueo-bronquial principal permeable. Grandes vasos mediastínicos de trayecto y calibre normal. Calcificaciones parietales aórticas y en arterias coronarias. Pulmones bien insuflados, sin imágenes de condensación. Nódulo de 4 mm en segmento posterior de LSD. Tenue aumento de densidad en vidrio esmerilado en las regiones superiores de ambos pulmones. No se observa derrame pleural. No se observa linfonodos mediastínicos aumentados de tamaño. Corazón de tamaño normal. Tiroides aumentada de tamaño discretamente heterogénea.

Impresión:
Hallazgos compatibles con bronquiolitis respiratoria. Pequeño nódulo pulmonar derecho de naturaleza indeterminada. Bocio difuso.